Hallazgos:
Tráquea permeable. Algunas imágenes de impactación mucosa en los bronquios para los segmentos basal posterior del LID y lingular. Bronquio para el lóbulo inferior izquierdo permeable y reexpansión del LII con atelectasia subsegmentaria. Sin imágenes de condensación. Opacidades reticulares aisladas en el segmento medial del lóbulo medio, sin cambios. Pequeños nódulos pulmonares bilaterales menores de 4 mm, algunos de ellos calcificados, sin cambios. No se observa aparición de nuevos nódulos. Superficies pleural y pericárdica sin alteraciones. Se ha resuelto el derrame pleural izquierdo. Corazón de tamaño normal. Grandes vasos mediastínicos de calibre y trayecto normales. No se identifica linfonodos mediastínicos mayores de 10 mm. No se observa lesiones óseas destructivas ni infiltrativas evidentes.

Impresión:
Pequeños nódulos pulmonares estables. Resolución del derrame pleural izquierdo. Resto sin cambios.